TC DE TÓRAX
DESCRIPCIÓN DE HALLAZGOS: Árbol tráqueo-bronquial principal permeable. No se observa imágenes de condensación. No se observa derrame pleural. Grandes vasos mediastínicos de trayecto y calibre normales, con algunas placas de ateroma calcificadas parietales en aorta descendente proximal. Linfonodo hiliar derecho y paracardiacos bilaterales de hasta 5 mm. Linfonodo paraesofágico de 7 mm. Corazón de tamaño normal. Nódulos hipodensos tiroideos, el mayor a izquierda de 8 mm.
IMPRESIÓN DIAGNÓSTICA: Pequeños nódulos tiroideos. Algunos linfonodos mediastínicos e hiliares derechos levemente aumentados de tamaño.